TOMOGRAFÍA COMPUTADA DE TÓRAX
HALLAZGOS: Tubo de pleurostomía en el hemitórax derecho, con extremo distal en la cisura menor. Examen técnicamente adecuado, con buena opacificación de la arteria pulmonar y sus ramas. No se observan defectos de llene en el árbol arterial pulmonar compatibles con trombos. Tronco de la arteria pulmonar de 29 mm de diámetro. Cámaras cardiacas de tamaño conservado, con relación VD/VI < 1. En el presente estudio se identifica atelectasia del lóbulo inferior derecho, con mínimo neumotórax y derrame pleural hiperdenso compatible con hemotórax. Moderado - severo enfisema subcutáneo anterolateral derecho e intra-muscular de los pectorales ipsilaterales. El resto estudio no muestra nuevos hallazgos de relevancia que consignar
IMPRESIÓN DIAGNÓSTICA: Examen sin evidencias de tromboembolismo pulmonar. Hemoneumotórax derecho de leve cuantía. Atelectasia del lóbulo inferior derecho. Moderado a severo enfisema en las partes blandas torácicas anterolaterales derechas. Resto estudio sin cambios.